Hallazgos:
Ascenso diafragmático, sin variación. Persisten focos parcheados de vidrio esmerilado peribroncovasculares pulmonares bilaterales que comprometen ambos lóbulos superiores e inferiores, de predominio en lóbulo inferior izquierdo, sin cambios significativos respecto del estudio previo. Discretas áreas de fibrosis con mínimo panal periférica bilateral, con compromiso de segmentos anteriores de ambos lóbulos superiores. No se identifican áreas de condensación. No hay evidencias de derrame pleural. Las cavidades cardíacas derechas aumentada de tamaño. Arteria pulmonar de 24 mm. Aorta de calibre normal, elongada. Troncos vasculares supraaórticos de calibres normales. No se han agregado adenopatías mediastino. Esófago normal. No se han agregado lesiones óseas destructivas. Esteatosis hepática difusa, sin variación.

Impresión:
Enfermedad pulmonar intersticial difusa sin cambios significativos respecto a estudio previo. Resto sin variación.